Hallazgos: Vía aérea principal permeable. No se observa focos de condensación. Material de sutura en el segmento basal posterior del lóbulo inferior izquierdo, donde se encontraban los nódulos espiculados descritos en estudio previo. Actualmente, hay una opacidad nodular de 18 mm retráctil, de aspecto residual postquirúrgico. Persiste sin cambios significativos en el compromiso intersticial fibroso pulmonar bilateral y el patrón micronodular de predominio en los lóbulos superiores. No han aparecido otros nódulos sospechosos. Mínimo derrame pleural izquierdo. Grandes vasos mediastínicos de calibre conservado. Calcificaciones parietales aórticas. Corazón de tamaño normal. Calcificaciones coronarias. No se observa derrame pericárdico. No se identifica adenopatías mediastínicas ni hiliares. Hernia hiatal por deslizamiento, con ascenso del fondo gástrico al tórax. Persiste compromiso osteoblástico difuso. No han aparecido fracturas. Grandes quistes parapiélicos bilaterales. Divertículos en segmentos visibles del colon, sin signos de complicación.
Impresión diagnóstica: Opacidad nodular pulmonar basal posterior izquierda y leve derrame pleural izquierdo, de aspecto residual postquirúrgico. Resto del examen sin cambios significativos.